HALLAZGOS:
Examen técnicamente adecuado, con buena opacificación de la arteria pulmonar y sus ramas. No se observan defectos de llene en el árbol arterial pulmonar compatibles con trombos. Tronco de la arteria pulmonar de 23 mm de diámetro. Cámaras cardiacas de tamaño conservado, con relación VD/VI < 1. Grandes vasos mediastínicos sin alteraciones. Aumento de número de linfonodos mediastínicos, los mayores de hasta 11 mm paraaorticos y paratraqueales inferiores izquierdos. Adenopatía hiliar derecha de 16 mm. Superficies pleurales y pericardio sin alteraciones. Árbol traqueo-bronquial principal permeable. Algunas sutiles opacidades en árbol en brote en el lóbulo superior derecho. Nódulo en vidrio esmerilado de 7 mm en el segmento superior del lóbulo inferior derecho. Bandas atelectásicas bibasales. Esqueleto torácico sin lesiones.

IMPRESIÓN DIAGNÓSTICA:
Examen sin evidencias de tromboembolismo pulmonar. Adenopatías mediastínicas e hiliar derecha. Escasas opacidades en árbol en brote, considerar etiología infecciosa. Nódulo pulmonar derecho en vidrio esmerilado, de naturaleza indeterminada. Bandas atelectásicas bibasales.